Descripción de hallazgos:
Examen limitado por artefacto de movimiento. Ascenso de hemidiafragma izquierdo. Árbol tráqueo-bronquial principal permeable. Arteria pulmonar aumentada de calibre, mide hasta 34 mm. Áreas de disminución de la densidad del parénquima pulmonar con menor representacion de los septos compatible con enfisema panlobulillar en el segmento apicoposterior del lóbulo superior y en el apical del inferior izquierdos. Engrosamiento pleural asociado a bronquiectasias por tracción apicales derechas de aspecto secuelar Focos de condensación subsegmentario basal izquierda, hacia lóbulo inferior y lingular, asociado a bandas atelectásicas bibasales. No se observa derrame pleural. No se observa linfonodos mediastínicos aumentados de tamaño. Corazón aumentado de tamaño, con calcificaciones nivel de válvula aórtica y arteria circunfleja izquierda. Ateromatosis calcica aórtica.

Impresión diagnóstica:
Examen sin evidencias de hernia diafragmática. Áreas de enfisema panlobulillar en el lóbulo superior e inferior izquierdos. Signos indirectos de hipertensión pulmonar. Focos de condensación subsegmentarios. Signos de congestión pulmonar. Cardiomegalia. Ateromatosis calcica aórtica. Ateromatosis calcica coronaria.